Tomografía computada de tórax

Hallazgos:
Exámen técnicamente limitado por artefacto de movimiento. En estas condiciones se observa árrbol traqueo-bronquial principal permeable, con algunos fenómenos de impactación mucosa en lóbulo medio y bronquiectasias cilíndricas en LID. Focos de condensación con disminución de volumen en LM y en segmentos posteriores del LID. Se observan dos nódulos pulmonares sólidos bien definidos, el primero ubicado en segmento basal posterior del LID (imagen 196) de 6 mm, y el segundo ubicado en segmento anterior del LII (imagen 239) de 4 mm. Superficies pleurales y pericardio sin alteraciones. Corazón de tamaño normal. Grandes vasos mediastínicos de trayecto y calibre normales. Mínimas calcificaciones parietales en arco aórtico y aorta desendente. No se observan linfonodos mediastínicos aumentados de tamaño. Espondilosis dorsal. Esqueleto torácico sin lesiones traumáticas ni infiltrativas evidentes.

Impresión diagnóstica:
Focos de condensación en lóbulo inferior derecho y lóbulo medio, sugerente de focos neumónicos, que sugiere controlar. Nódulos pulmonares de naturaleza indeterminada.